Tomografía computada de tórax

Hallazgos:
Tráquea y bronquios principales permeables. Leve deformación de la pared izquierda de la tráquea subglótica, sin estenosis significativa. Pulmones de volumen y arquitectura conservados, leve enfisema de distribución preferente paraseptal y predominio lóbulos superiores. Tenues opacidades centrolobulillares de predominio lóbulos inferiores. Opacidades de relleno alveolar parcheadas en el segmento posterior del lóbulo superior derecho, sin áreas de cavitación. Esta opacidad no era evidente en estudio previo. Adenopatías mediastínicas paratraqueales, subcarinales y en hilio pulmonar derecho, sin cambios significativos. Leve derrame pericárdico. No observo derrame pleural. Sonda enteral con extremo distal dirigido hacia el abdomen. En la imagen de abdomen superior se aprecia hepatoesplenomegalia.

Impresión diagnóstica:
Opacidades de relleno alveolar en lóbulo superior derecho, consistente con neumonía. Resto sin cambios significativos.